Informe de TC de tórax
Hallazgos: Vía aérea principal permeable, con algunas secreciones en la tráquea. Leve engrosamiento de las paredes bronquiales central. Algunas bronquiectasias cilíndricas en el lóbulo superior izquierdo. Enfisema paraseptal sustancial. No se observa focos de condensación. Opacidades en vidrio esmerilado y reticulares pulmonares periféricas bilaterales, de predominio basal, sin panalización y con algunas bronquiolectasias por tracción. No se identifica nódulos pulmonares de carácter sospechoso. No se observa derrame pleural. Engrosamientos pleuroparenquimatosos apicales bilaterales, mayores a izquierda. Grandes vasos mediastínicos permeables y de calibre normal. Calcificaciones parietales aórticas. Placa no calcificada concéntrica en el segmento proximal de la arteria subclavia izquierda que determina estenosis de aproximadamente 50% de calibre del lumen. Corazón con dilatación del VI, que presenta adelgazamiento de la pared lateral, con un área lineal hipodensa subendocárdica. No se observa derrame pericárdico. Pequeñas calcificaciones coronarias. Tiroides aumentada de tamaño, con nódulos hipodensos bilaterales. No se observaron adenopatías. Muy pequeña hernia hiatal por deslizamiento. No se observa lesiones óseas de carácter agresivo.
Impresión: Sin evidencia de diseminación torácica. Enfisema y signos de enfermedad pulmonar difusa con algunos elementos de fibrosis, con patrón de probable neumonía intersticial usual. Secuela de infarto de pared lateral del VI. Ateromatosis aortocoronaria de troncos supraaórticos, con estenosis de 50% en arteria subclavia izquierda. Bocio nodular. Algunas bronquiectasias bilaterales.